Antecedentes clínicos: Cáncer de endometrio. Se compara con examen de junio de 2017.
Descripción de hallazgos: Vía aérea principal permeable. No se observa focos de condensación. Persiste leve retículo subpleural bibasal, asociado a escasas bronquiolectasias por tracción, sin panalización, de similar extensión que en examen previo. Nódulo sólido en el segmento lateral del lóbulo medio de 5 mm, sin cambios. No han aparecido otros nódulos. No se observa derrame pleural. Grandes vasos mediastínicos permeables y de calibre conservado. Calcificaciones en la raíz aórtica. Corazón de tamaño conservado. No se observa derrame pericárdico. Linfonodos mediastínicos de tamaño normal. Esqueleto torácico sin lesiones infiltrativas.
Impresión: Examen sin cambios significativos.